INFORME DE TC DE TÓRAX

DESCRIPCIÓN DE HALLAZGOS:
Árbol traqueo-bronquial principal permeable. Pulmones sin imágenes de condensación ni nódulos. Superficies pleurales y pericardio sin alteraciones. Corazón de tamaño normal. Grandes vasos mediastínicos de trayecto y calibre normales. Tenue ateromatosis aórtica. No se observa adenopatías según criterio de tamaño. Nódulos hipodensos tiroideos de hasta 11 mm en el lóbulo tiroideo izquierdo. Pequeña hernia hiatal. Esqueleto torácico sin evidencia de lesiones traumáticas ni destructivas. Espondilosis dorsal multisegmentaria. Esclerosis de la plataforma anterosuperior del cuerpo vertebral T3, posiblemente degenerativo.

IMPRESIÓN DIAGNÓSTICA:
Examen sin evidencias de diseminación de primario conocido en el tórax. Ateromatosis aórtica. Nódulos tiroideos. Pequeña hernia hiatal.